HALLAZGOS: Lobectomía inferior derecha. Persiste condensación y atelectasia del lóbulo medio. Tubo de drenaje pleural derecho de ubicación posterior en relación a la parte alta del derrame, a la altura de la aurícula izquierda. El catéter de pig tail se encuentra en la base de este hemitórax, bien situado en el espesor de la colección. En correspondencia con este drenaje ha disminuido el derrame pleural y la cantidad de neumotórax también tabicado en este mismo nivel. A izquierda persiste un moderado derrame pleural sin signos de loculación. En el parénquima pulmonar se aprecian focos de aumento de densidad en vidrio esmerilado en ambos pulmones, lo que puede estar dado por algún grado de distress o compromiso infeccioso pulmonar, que impresiona haber disminuido en su densidad al comparar con estudio anterior del 18 de septiembre. Tubo traqueal apoyado en la carina. Grandes vasos y corazón sin variación. No se observa derrame pericárdico. Fracturas costales derechas.
IMPRESIÓN DIAGNÓSTICA: Disminución del derrame pleural y neumotórax derecho en correspondencia con un tubo de drenaje pig tail, en la base de este hemitórax. Moderado derrame pleural izquierdo. Disminución de la densidad de las opacidades pulmonares visibles en estudio anterior. Tubo traqueal en situación baja, a la altura de la carina.